HALLAZGOS:
Árbol traqueo-bronquial principal permeable. No se observan imágenes de condensación. Tenues aéreas de opacidad en vidrio esmerilado en segmento lingular y basal medial derecho. Nódulo sólido de 6 mm en segmento lateral del lóbulo medio (imagen 176). Nódulo 3 mm en el lóbulo superior izquierdo (imagen 142). Superficies pleurales y pericardio sin alteraciones. Corazón de tamaño normal. Dilatación de la aorta ascendente con un diámetro de hasta 42 mm. Tronco de la arteria pulmonar de calibre conservado Origen común de tronco arterial braquiocefálico y carótida común izquierda. Leve ateromatosis aortica. No se observan linfonodos mediastínicos aumentados de tamaño. Esqueleto torácico sin lesiones traumáticas ni infiltrativas evidentes.

IMPRESIÓN:
Nódulo pulmonar en lóbulo medio, inespecífico. Leve dilatación de aorta ascendente.